Tomografía computada de tórax
Hallazgos: Se logra adecuado contraste a nivel de arteria pulmonar y ramas segmentarias. No se observan defectos de llene sugerentes de trombos. Arteria pulmonar a nivel de la bifurcación de calibre normal. Cámaras cardiacas de tamaño normal, sin desviación de septo y con relación VD/VI menor a 1. Árbol tráqueo-bronquial principal permeable. Contenido con aspecto de secreción en traquea. Grandes vasos mediastínicos de trayecto y calibre normal. Ateromatosis aórtica. Áreas parcheadas en vidrio esmerilado de predominio periférico y en LII. Atelectasias bibasales de predominio a izquierda. No se observa derrame pleural. No se observa linfonodos mediastínicos aumentados de tamaño.
Impresión: Examen sin evidencia de tromboembolismo pulmonar. Pequeñas áreas parcheada en vidrio esmerilado, inespecíficas.